TC de tórax
Hallazgos: No se observan defectos de llene sugerentes de trombos. Aorta torácica de trayecto y calibre conservado en todos sus segmentos. No se observan áreas de estenosis, dilatación aneurismática, ni flaps de disección. Arteria pulmonar a nivel de la bifurcación de calibre normal. Mide hasta 23 mm. Cámaras cardiacas con aparente aumento de tamaño del ventrículo izquierdo, sin desviación de septo y con relación VD/VI menor a 1. Árbol tráqueo-bronquial principal permeable. Grandes vasos mediastínicos de trayecto y calibre normal. Pulmones bien insuflados, sin imágenes de condensación ni nódulos. No se observa derrame pleural. No se observa linfonodos mediastínicos aumentados de tamaño. Aplastamiento parcial de los cuerpos vertebrales 4° y 5°, con signos de esclerosis, sin compromiso del canal raquídeo. No se observan lesiones destructivas o aumento de partes blandas asociado. Tiroides levemente aumentada de volumen.
Impresión: Aplastamiento parcial de los cuerpos vertebrales 4° y 5°.